TOMOGRAFÍA COMPUTADA DE TÓRAX

DESCRIPCIÓN DE HALLAZGOS:
Arbol traqueo-bronquial principal permeable. No se observan imágenes de condensación. Nódulos en segmento lateral del lóbulo inferior derecho y basales inferiores izquierdos, sin cambios respecto a estudio previo (imágenes 88, 82, serie 2). (Imagen 136 y 95 de la serie 3). El nódulo mal delimitado del LM ya no es visible. Superficies pleurales sin alteraciones. Corazón de tamaño normal. Pericardio sin alteraciones. Grandes vasos mediastínicos de calibre y trayecto conservado. Calcificaciones parietales en aorta, troncos supraaórticos y coronarias. Linfonodos mediastínicos paratraqueales, subcarinales, aortopulmonares y prevasculares de hasta 6 mm. Cambios degenerativos multisegmentarios en columna dorsal y articulación gleno-humeral derecha. Aumento de la densidad del cuerpo vertebral D8 mas evidente que en estudio previo.

IMPRESIÓN:
Nódulos pulmonares bilaterales, en su mayoría sin cambios respecto a estudio previo, salvo el del LM que ya no es visible. Aumento de la densidad de cuerpo vertebral dorsal medio, sugerente de lesión secundaria. Ateromatosis cálcica aortocoronaria.